TOMOGRAFÍA COMPUTADA DE TÓRAX

DESCRIPCIÓN DE HALLAZGOS:
Árbol tráqueo bronquial principal permeable. En el parénquima pulmonar se observa atelectasia en ambos lóbulos inferiores, en el contexto de moderado derrame pleural bilateral, sin realce significativo de las hojas pleurales. En el espesor del lóbulo inferior izquierdo atelectásico hay dos áreas cuneiformes periféricas hipodensas ¿infartos? Aorta y arteria pulmonar de calibre normal, no observo defectos de llene en este estudio no angiografico. Vía venosa central por vía yugular derecha con extremo a distal en vena cava superior. Corazón de tamaño normal, no hay alteraciones pericárdicas. Sonda enteral por esófago torácico con extremo distal dirigido hacia el abdomen. No observo adenopatías mediastínicas. No hay signos de neumotórax.

IMPRESIÓN:
Moderado derrame pleural bilateral, atelectasia de ambos lóbulos inferiores. Dos áreas hipodensas en el lóbulo inferior izquierdo ¿pequeños infartos pulmonares?